Descripción de hallazgos: Árbol traqueobronquial principal permeable. Parénquima pulmonar sin imágenes de condensación. Nódulo de 6 mm en segmento anterior del LSD (imagen 155) y nódulo de 3 mm en el segmento basal anteromedial del LII (imagen 219), ambos sin cambios significativos. Superficies pleurales y pericardio sin alteraciones. Corazón de tamaño normal. Grandes vasos mediastínicos de trayecto y calibre normales. No se observa linfonodos mediastínicos aumentados de tamaño. No se aprecia lesiones óseas traumáticas ni destructivas.
Impresión diagnóstica: Nódulos pulmonares sin cambios.